Informe de TC de tórax

Descripción de hallazgos:
Árbol traqueo bronquial principal permeable. Grandes vasos mediastínicos de trayecto y calibre conservado. Pulmones adecuadamente insuflados, sin imágenes de condensación ni nódulos. No se observan linfonodos mediastínicos aumentados de tamaño. No se observa derrame pleural ni neumotórax. Corazón de tamaño normal. No se observa derrame pericárdico. Pectus excavatum, con depresión máxima esternal de 25 mm. Indice de Haller de 3.5. Índice de rotación cardiaca de 40 grados.

Impresión:
Pectus excavatum moderado, sin rotación cardiaca significativa.